Informe de TC de tórax
Hallazgos: Vía aérea central principal permeable. Leve dilatación bronquial cilíndrica en el lóbulo medio y lóbulos inferiores. No se observa focos de condensación ni nódulos sospechosos. Superficies pleurales sin alteraciones. Corazón de tamaño normal. Pericardio fino. Grandes vasos mediastínicos permeables, dilatación de la aorta ascendente hasta 40 mm y de la raíz aórtica hasta 42 mm en la región sinusal, en este estudio no gatillado. Ateromatosis cálcica en arco aórtico, aorta descendente y en vasos supraaórticos, con placas hipodensas de superficie irregular en aorta descendente. Disminución de tamaño de la paratraqueal inferior izquierda, actualmente mide 9 mm (versus 11 mm en estudio previo). No han aparecido otras adenopatías. Esqueleto torácico sin lesiones infiltrativas. Reservorio de quimioterapia en región pectoral derecha con extremo distal en vena cava superior.
Impresión: Disminución de tamaño de la adenopatía paratraqueal inferior izquierda. Algunas bronquiectasias bilaterales. Dilatación de raíz aórtica y aorta ascendente. Ateromatosis aórtica.